Informe de TC de tórax
Hallazgos: Árbol traqueo-bronquial principal permeable Desviación de la tráquea torácica alta hacia la derecha, secundario a bocio nodular con extensión intratorácica, heterogéneo y con algunas calcificaciones. Pulmones adecuadamente insuflados. No se identifican imágenes de condensación, ni nódulos mayores de 6 mm. Superficies pleurales y pericardio sin alteraciones. Corazón de tamaño normal. Grandes vasos mediastínicos de calibre y trayecto conservados. Placas de ateroma de la aorta descendente. No se identifican linfonodos mediastínicos aumentado de tamaño. Esqueleto torácico sin lesiones óseas destructivas. Deformidad del cuerpo vertebral "en mariposa" T9. Espondilosis dorsal multisegmentaria.
Impresión: Bocio nodular con componente intratorácico, que desplaza la tráquea.